TC DE TÓRAX

HALLAZGOS:
Árbol traqueo-bronquial principal permeable. Nódulo sólido de 6 mm en segmento posterior del LSD (imagen 60). Otros dos nódulos sólidos calcificados de hasta 2mm, de aspecto benigno, en segmentos anterior del LSD y lateral del LM. Superficies pleurales y pericardio sin alteraciones. Grandes vasos mediastínicos sin alteraciones. Ateromatosis cálcica de la aorta leve. Reservorio de quimioterapia izquierdo con extremo distal en VCS. Linfonodos mediastínicos de tamaño normal. Corazón de tamaño normal Esqueleto torácico sin lesiones. Lesiones hipodensas en parénquima hepático. Imagen radiolúcida de 11 mm de diámetro en el cuerpo vertebral L1, de aspecto no agresivo, sin cambios, que puede corresponder a un hemangioma.

IMPRESIÓN:
Nódulo sólido en LSD de naturaleza indeterminada. Ateromatosis cálcica de la aorta leve